Informe de TC de tórax

Hallazgos:
Árbol tráqueo-bronquial principal permeable. Pulmones bien insuflados, sin imágenes de condensación ni nódulos. No se observa derrame pleural ni neumotórax. No se observan linfonodos mediastínicos aumentados de tamaño. Grandes vasos mediastínicos de trayecto y calibre normal. Corazón de tamaño normal. En la epífisis proximal del humero derecho se observa una lesión osteoblástica que se extiende a la metáfisis proximal con destrucción de la cortical lateral.

Impresión:
Lesión osteoblástica humeral derecha de aspecto agresivo. No se observan signos de diseminación intra-torácica.